Tomografía computada de tórax

Antecedentes clínicos:
Shock séptico reciente, dificultad de la marcha.

Hallazgos:
Árbol traqueobronquial principal permeable. No se identifica foco de condensación ni nódulos sospechosos. Quiste aéreo subpleural de 18 mm en el lóbulo inferior izquierdo, inespecífico. No se observa derrame pleural. Grandes vasos mediastínicos de calibre conservado, el tronco pulmonar mide 30 mm. Corazón de tamaño normal. Leve derrame pericárdico. No se identifica adenopatías mediastínicas ni hiliares. El estudio con ventana ósea no muestra lesiones traumáticas ni destructivas en el tórax. Pequeña hernia hiatal por deslizamiento. Calcificación puntiforme en región mamaria izquierda.

Impresión:
Leve derrame pericárdico. Pequeña hernia hiatal.